TC DE TÓRAX

HALLAZGOS:
Árbol tráqueo-bronquial principal permeable. Grandes vasos mediastínicos de trayecto y calibre normal. Ateromatosis aórtica y de arterias coronarias Severo enfisema pulmonar centrolobulillar y paraseptal, de predominio en lóbulos superiores y más acentuado a derecha. Pulmones sin imágenes de condensación. Opacidades lineales de aspecto cicatricial en segmento ápico posterior del lóbulo superior izquierdo. Bandas atelectásicas subsegmentarias bilaterales en lóbulos inferiores. Nódulo de 4 mm de aspecto sólido, contornos lisos, en segmento antero medial lóbulo inferior izquierdo. No se observa derrame pleural. No se observa linfonodos mediastínicos aumentados de tamaño. Corazón de tamaño normal.

IMPRESIÓN:
Cambios cicatriciales en el LSI. Pequeño nódulo pulmonar basal izquierdo de naturaleza indeterminada. Enfisema pulmonar Ateromatosis aórtica y coronaria.